TOMOGRAFÍA COMPUTADA DE TÓRAX
DESCRIPCIÓN DE HALLAZGOS: Vía aérea central permeable. Pulmones adecuadamente insuflados, sin imágenes de condensación. Trazas de enfisema. No se observan nódulos pulmonares sospechosos. Corazón y grandes vasos del mediastino de calibre y trayecto normal. Cambios postquirúrgicos de gastrectomía. Superficies pleurales, pericardio sin alteraciones.
IMPRESIÓN: Sin evidencia de diseminación torácica.